TC de tórax

Antecedentes:
Accidente cerebrovascular.

Hallazgos:
Tubo traqueal bien situado. Vía aérea permeable. Opacidades nodulares centrolobulillares bilaterales más confluentes y de mayor tamaño en las regiones inferiores. Algunas de las opacidades con distribución peribronquial en los lóbulos inferiores. Vidrio esmerilado central en los lóbulos inferiores. Ascenso del hemidiafragma izquierdo. Leve derrame pleural izquierdo. Corazón y grandes vasos sin cambios. Vías venosas en vena cava superior. No se observa adenopatías hiliares o mediastínicas. Estructura ósea sin lesiones. Quiste hepático y renal izquierdo. Mínima cantidad de líquido libre intraabdominal

Impresión:
Opacidades nodulares centrolobulillares bilaterales, posiblemente de origen inflamatorio. ¿Aspiración?